Tomografía computada de tórax

Hallazgos:
Árbol traqueo-bronquial principal permeable. Pulmones sin imágenes de condensación ni nódulos de aspecto sospechoso. Tenue opacidad nodular en vidrio esmerilado en el segmento apical del lóbulo superior derecho (imagen 88), inespecífica y sin cambios. No se identifica derrame pleural ni neumotórax. Corazón de tamaño normal. Pericardio sin alteraciones. Grandes vasos mediastínicos de trayecto y calibre normales. Escasas placas ateromatosas calcificadas aórticas y de vasos supraaórticos. No se observa linfonodos mediastínicos aumentados de tamaño. Cambios degenerativos en segmentos medios de la columna dorsal. No se observa lesiones destructivas Catéter con reservorio en región pectoral izquierda con extremo distal en vena cava superior. Glándula tiroides aumentada de tamaño.

Impresión:
Examen sin hay evidencias de diseminación torácica de primario conocido. Leve ateromatosis aórtica y de vasos supraaórticos. Bocio.